Antecedentes clínicos: EPOC.
Descripción de hallazgos: Tráquea y bronquios permeables. Tráquea con morfología en "vaina de sable" hallazgo que se observa en casos de EPOC. Secreciones traqueobronquiales. Engrosamiento bronquial de predominio en los lóbulos inferiores. Enfisema pulmonar centrolobulillar mayor la regiones medias y superiores. Pequeños nódulos pulmonares de 3 mm en los lóbulos superiores, dos a derecha y uno izquierda. Granuloma parcialmente calcificado a derecha. No se observan focos de condensación. Opacidad de aspecto atelectásico basal izquierdo. Superficies pleurales normales, sin derrame. Aumento calibre de la aorta ascendente mide 41 mm. La aorta descendente mide 30 mm. Tronco de la arteria pulmonar de calibre en el límite de la normalidad del (30 mm). Calcificaciones parietales aórticas y en arterias coronarias. Corazón de tamaño normal. No se observan linfonodos mediastínicos o hiliares aumentados de tamaño. Vía biliar dilatada, posiblemente en contexto postquirúrgico. Quiste renal izquierdo. No se identifican lesiones óseas.
Impresión diagnóstica: Enfisema pulmonar. Signos inflamatorios bronquiales. Aterosclerosis aórtica y coronaria. Leve dilatación de aorta ascendente.